TC de tórax
Descripción de hallazgos: Sonda naso enteral con extremo distal en curvatura mayor del estómago. Árbol traqueo bronquial principal permeable. Grandes vasos mediastínicos de trayecto normal. Dilatación de la arteria pulmonar, mide 35 mm a nivel del tronco. Pulmones adecuadamente insuflados sin imágenes de condensación no nódulos. Atelectasia subsegmentaria basal izquierda. No se observan linfonodos mediastínicos aumentados de tamaño. No se observa derrame pleural. Corazón de tamaño normal.
Impresión: Aumento de calibre de la arteria pulmonar. Bandas atelectásicas basales izquierdas.